ANTECEDENTES CLÍNICOS:
Neoplasia testicular. Control. Se compara con tomografía de 24 mayor de 2018.

HALLAZGOS:
Tráquea y bronquios permeables. El nódulo del lóbulo superior izquierdo se observa de mayor tamaño pero de contornos mal delimitados en este control. Medía 7 mm y mide 17 mm (imagen 110). Un nódulo del lóbulo medio no presenta cambios de tamaño, mide 4 mm (imagen 97). No se observan focos de condensación ni derrame pleural. Aorta torácica y arteria pulmonar de calibre conservado. Corazón de tamaño normal. No se observan adenopatías hiliares o mediastínicas. Estructura ósea sin lesiones.

IMPRESIÓN DIAGNÓSTICA:
Nódulo lingular de mayor tamaño en estudio previo, sin embargo de contornos mal delimitados, lo que puede ser secundario a una respuesta al tratamiento. Nódulo del lóbulo medio sin variaciones. Se sugiere control.